Tomografía computada de tórax

Hallazgos:
Tubo endotraqueal con extremo distal a nivel de la carina. Árbol traqueo-bronquial principal permeable. Pulmones hipo insuflados. Atelectasias completas de ambos lóbulos inferiores y parcial del LSD. Sin imágenes de condensación ni nódulos sospechosos en los segmentos ventilados. Severo derrame pleural bilateral, mayor a derecha. Corazón aumentado de tamaño, a expensas de ambas aurículas, con un trombo intracavitario en la orejuela izquierda, de 35 mm. Rodeado de medio de contraste (no adosado). No se observa derrame pericárdico. El tronco de la arteria pulmonar se encuenta dilatado, mide 32 mm. Resto de los grandes vasos mediastínicos de trayecto y calibre normal. Ateromatosis aorto-coronaria. Dos catéteres yugulares derechos y uno yugular izquierdo, con extremos distales en VCS. No se observan linfonodos mediastínicos aumentados de tamaño. Cambios degenerativos en columna dorsal. Sonda enteral con extremo distal infradiafragmático.

Impresión diagnóstica:
Cardiomegalia, con trombo intracavitario en orejuela izquierda. Signos de hipertensión pulmonar. Severo derrame pleural bilateral, con atelectasias secundarias.